Hallazgos: Árbol traqueo-bronquial principal permeable. Cambios postquirúrgicos de lobectomía inferior derecha, con derrame pleural moderado, de menor cuantía que en estudio previo, no loculado. No se observa imágenes de condensación ni nódulos sospechosos de malignidad. Trazas de enfisema centrolobulillar. Superficies pleurales y pericardio sin alteraciones. Corazón de tamaño normal. Calcificaciones coronarias. Signos de trombosis crónica de vena innominada y porción proximal de vena cava superior, el resto de los grandes vasos mediastínicos de calibre y trayecto conservado. Calcificaciones parietales del arco aórtico y aorta descendente, también se observa placas no calcificadas de superficie ulcerada en aorta descendente y origen de la arteria subclavia izquierda.. No se observan adenopatías mediastínicas. Reservorio de quimioterapia en área pectoral izquierda, con extremo distal insinuado en vena cava superior. Pequeña lesión esclerótica en arco posterior de 10ª costilla izquierda. No se observan lesiones óseas infiltrativas evidentes. Costilla cervical bilateral.
Impresión diagnóstica: Lobectomía inferior derecha. Moderado derrame pleural derecho, de menor cuantía que en estudio previo. Ateromatosis aortocoronaria. Trombosis venosa crónica innominada y de vena cava superior.